TOMOGRAFÍA COMPUTADA DE TÓRAX
HALLAZGOS: Árbol traqueo-bronquial principal permeable. Impactaciones mucosas en la vía aérea distal del lóbulo medio. Pulmones adecuadamente insuflados, sin imágenes de condensación ni nódulos mayores de 5 mm. Nódulo sólido de 3 mm adyacente a la cisura menor, con aspecto de linfonodo. Mínimo enfisema paraseptal. Superficies pleurales y pericardio sin alteraciones. Corazón de tamaño normal. Grandes vasos mediastínicos de trayecto y calibre normales. No se observan linfonodos mediastínicos aumentados de tamaño. Reservorio de quimioterapia en plano subcutáneo de la región clavicular derecha, con extremo distal en vena cava superior. Probable fractura antigua de la apófisis espinosa de T7. No se observa lesiones óseas destructivas.
IMPRESIÓN DIAGNÓSTICA: Examen sin evidencia de diseminación torácica de primario conocido. Mínimo enfisema pulmonar.